Tomografía computada de tórax
Descripción de hallazgos: Examen técnicamente adecuado con suficiente contraste a nivel de la arteria pulmonar. No se observan defectos de llene en el tronco de la arteria pulmonar ni en sus principales ramas. El tronco de la arteria pulmonar mide 29 mm. Relación VD/VI menor a 1. Aorta de trayecto y calibre conservado. Placas ateromatosas aórticas calcificadas. El corazón aumentado de tamaño en forma global. dispositivo marcapasos en pared torácica izquierda con tres cables de electrodos llegando en VD, al seno coronario y aurícula derecha. No se observa derrame pericárdico. Dilatación de la vena cava inferior y reflujo a las venas hepáticas. Superficies pleurales sin alteraciones. Derrame pleural bilateral de leve a derecha y mínimo izquierda No se observan linfonodos mediastínicos mayores de 10 mm de diámetro menor. Árbol traqueobronquial principal permeable. Engrosamiento bronquial bilateral y leve dilatación bronquial basal. Engrosamiento del intersticio interlobulillar en forma bilateral, con áreas de mosaico perfusión. Pequeñas calcificaciones parenquimatosas periféricas basales. Hígado con disminución de su tamaño, y bordes nodulares. No se identifican lesiones focales. Clips de colecistectomía en el lecho vesicular. Ascitis perihepática. Aumento difuso de la densidad del tejido adiposo subcutáneo. Porciones visibles del esqueleto, sin lesiones traumáticas ni destructivas evidentes.
Impresión: Examen sin evidencias de tromboembolismo pulmonar. Cardiomegalia. Engrosamiento bronquial, del intersticio interlobulillar asociado a áreas de mosaico de perfusión que impresionan corresponder a signos edema pulmonar. Derrame pleural bilateral, leve a derecha y mínimo a izquierda. Signos de daño hepático crónico y ascitis perihepática. Ateromatosis aórtica calcificada.